TC DE TÓRAX

HALLAZGOS:
Aorta y arteria pulmonar de calibre normal. Corazón tamaño normal. No se observa derrame pericárdico. No se observa adenopatías mediastínicas. Tráquea y bronquios principales permeables. Pulmones bien insuflados, sin imágenes de condensación ni masas. Nódulo pulmonar de 5 mm en el segmento basal-lateral del lóbulo inferior izquierdo No se observa derrame pleural ni neumotórax. Fracturas costales antiguas consolidadas a izquierda.

IMPRESIÓN DIAGNÓSTICA:
Nódulo pulmonar izquierdo de naturaleza indeterminada.